Hallazgos: Árbol traqueo-bronquial principal permeable. Bronquio traqueal para el segmento apical del LSD, conocido. Bronquiectasias quísticas del LID, sin cambios. Grandes vasos mediastínicos de trayecto y calibre normales. No han aparecido imágenes de condensación. Estabilidad de los pequeños nódulos centrolobulillares en vidrio esmerilado de 4 mm en segmento basal posterior del LID (imágenes 252 y 267). No han aparecido nuevos nódulos. Tenue patrón de atenuación en mosaico pulmonar bilateral. Superficies pleurales sin alteraciones. No hay derrame pleural. No se observa linfonodos mediastínicos aumentados de tamaño. Corazón de tamaño normal. No se observa derrame pericárdico. Esqueleto torácico sin lesiones infiltrativas ni traumáticas. Tiroides de tamaño conservado, con pequeños nódulos tiroideos hipodensos bilaterales, sin cambios. Reservorio de quimioterapia en región pectoral derecha, con catéter cuyo extremo distal se ubica en vena cava superior.
Impresión: Sin evidencias de diseminación secundaria y sin cambios.